TOMOGRAFÍA COMPUTADA DE TÓRAX
HALLAZGOS: Respecto al estudio previo persisten las adenopatías axilares, mediastínicas para traqueales superiores e inferiores y subcarinales, en similar número que en estudio previo. Se ha hecho mas evidente engrosamiento de tejido linfoide en torno a la arteria interlobar en el hilio pulmonar izquierdo. El derrame pericárdico y el derrame pleural derecho han aumentado. Corazón de tamaño normal. Cánula de traqueostomía bien posicionada. Bronquios principales permeables. Opacidades de relleno alveolar peribronquiales en ambos campos pulmonares y atelectasia parcial del lóbulo inferior izquierdo y completa del lóbulo inferior derecho en relación a derrame ya descrito.
IMPRESIÓN DIAGNÓSTICA: Aparición de opacidades pulmonares bilaterales, posiblemente de origen inflamatorio inflamatorio. Aumento del derrame pleural derecho y aumento del derrame pericárdico. Estabilidad de las adenopatías mediastinicas, hiliares y axilares.